TC de tórax
Descripción de hallazgos: Árbol traqueobronquial principal permeable. No se observan imágenes de condensación. Pequeños nódulos pulmonares en lóbulo medio, lóbulo superior y lóbulo inferior a izquierda, de hasta 5 mm, que no han variado significativamente de tamaño desde el 2010. No se observa derrame pleural ni neumotórax. Grandes vasos mediastínicos de calibre normal. Corazón de tamaño normal. Leve cantidad de líquido pericárdico. Linfonodos paracardiacos derechos de hasta 5 mm, sin cambios. Pequeña hernia diafragmática posterior derecha con contenido adiposo.
Impresión diagnóstica: Nódulos pulmonares bilaterales estables en tamaño.